Antecedentes: Neoplasia gástrica operada. Control. Se compara con tomografía de junio de 2016.
Hallazgos: Tráquea y bronquios permeables, de calibre conservado. Parénquima pulmonar sin focos de condensación. En el lóbulo inferior izquierdo se observan dos pequeños nódulo de 3 mm, sin variaciones. No han aparecido otros nódulos. No se observa derrame pleural. Aorta torácica de trayecto y calibre conservado. Prótesis aórtica de morfología normal. El tronco de la arteria pulmonar de calibre normal. Corazón aumentado de tamaño. Prótesis valvular mitral. Calcificaciones en la válvula aórtica. No se observan adenopatías mediastínicas o hiliares. Signos de trombosis venosa crónica en el tronco braquiocefálico izquierdo y vena yugular de este mismo lado. Pequeño nódulo tiroideo izquierdo. Suturas metálicas en este permeables.
Impresión diagnóstica: Pequeños nódulos pulmonares sin cambios. Resto del estudio también sin variaciones.